Informe de TC de tórax

Descripción de hallazgos:
Raíz y aorta torácica de calibre normales en todos sus segmentos visualizados, con un diámetro máximo a nivel de la aorta ascendente de 30 mm. A nivel del diafragma mide de 23 mm. Presenta numerosas placas ateromatosas hipodensas parcialmente calcificadas, siendo algo mayores en el arco. No se identifican estenosis, flap de disección ni imágenes que sugieran hematomas intramurales a nivel torácico. Troncos supraaórticos permeables, con placas ateromatosas, identificando una calcificada de mayor tamaño en el origen de la arteria subclavia izquierda, pero que no determina estenosis significativa. Origen común de la arteria carótida común izquierda y del tronco braquiocefálico. Tronco de la arteria pulmonar de calibre normal, mide 20 mm. Corazón de tamaño normal. Algunas calcificaciones en el plano valvular aórtico. Calcificaciones abundantes en vasos coronarios. Stents en arteria circunfleja que presenta disminución del lumen en su tercio medio, no identificando paso de contraste hacia distal, hallazgo que puede estar determinado por bajo flujo u obstrucción. Pericardio sin alteraciones. Vìa aérea principal permeable. Divertículos traqueales posterolaterales derechos. Paredes bronquiales engrosadas. Leve retículo periférico subpleural de predominio en ambos lóbulos inferiores, asociado a tenues opacidades en vidrio esmerilado y quistes aéreos agrupados de aspecto enfisematoso, siendo estos últimos de mayor cuantía en lóbulo inferior derecho. Bandas parenquimatosas bibasales. No se observan focos de condensación ni nódulos sospechosos mayores de 5 mm. Enfisema paraseptal substancial y centrolobulillar moderado, mayor en lóbulos superiores, donde se identifica la presencia de bullas apicales, con una de hasta 51 mm a derecha. No se observa derrame pleural. No se identifican linfonodos mediastínicos aumentados de tamaño. Esqueleto torácico sin lesión de aspecto destructivo evidentes. Marcapasos en región pectoral izquierda con electrodos en aurícula y ventrículo derechos. Pequeño nódulos hipodensos tiroideos izquierdos de hasta 5 mm.

Impresión:
Ateromatosis aórtica y de vasos supraaórticos. Enfermedad ateromatosa de vasos coronarios, con Stent en circunfleja con signos de reestenosis u obstrucción. Enfisema pulmonar moderado con bullas apicales y signos de fibrosis incipiente, posiblemente en contexto de hábito tabáquico.